Informe de TC de tórax

Hallazgos:
Examen espirado. Árbol tráqueo-bronquial principal permeable. Grandes vasos mediastínicos de trayecto y calibre normal. Múltiples calcificaciones en cayado de la aorta y troncos supraaórticos. Pulmones hipoinsuflados, sin sombras de condensación ni nódulos. Pequeñas atelectasias pasivas en ambos lobulos inferiores, mayor a derecha. Moderado derrame pleural bilateral, levemente mayor a derecha. No se observa linfonodos mediastínicos aumentados de tamaño. Corazón de tamaño aumentado. Calcificaciones en arterias coronarias.

Impresión:
Derrame pleural bilateral. Atelectasias bibasales. Ateromatosis de la aorta.